Hallazgos:
Vía aérea principal permeable. No se observan focos de condensación. Persiste imagen nodular de 3,5 mm en el segmento superior del lóbulo inferior izquierdo, sin variaciones. Pequeño nódulo de 2 mm lingular inferior, de discreto menor tamaño que en examen previo (medía 3 mm). La imagen nodular previamente descrita en el segmento basal anterior del lóbulo inferior derecho persiste sin cambios, impresiona corresponder a impactación mucosa. No han aparecido nuevos nódulos. No se observa derrame pleural. Grandes vasos mediastínicos de trayecto y calibre conservado. Corazón de tamaño normal. Linfonodos mediastínicos de tamaño normal. Reservorio de quimioterapia en pared torácica anterior derecha con catéter con extremo en aurícula derecha.

Impresión:
Pequeño nódulo pulmonar izquierdo sin variaciones significativas.